HALLAZGOS: Vía aérea principal permeable, con secreciones en el lumen de la tráquea. No se observa focos de condensación ni nódulos pulmonares sospechosos. No se observa derrame pleural. Superficie pleural lisa. Grandes vasos mediastínicos de calibre conservado. Calcificaciones parietales en el arco aórtico, origen de los troncos supraaórticos y aorta descendente, no se observa compromiso cálcico significativo de la aorta ascendente, aunque hay algunas placas en los senos de Valsalva. No se observa calcificaciones en las arterias subclavias. Corazón de tamaño conservado. Extensas calcificaciones en arterias coronarias. No se observa derrame pericárdico. Linfonodos mediastínicos de tamaño normal. Esqueleto torácico sin lesiones infiltrativas.
IMPRESIÓN: Ateromatosis aortocoronaria.